Informe de TC de tórax
Hallazgos: Traquea y bronquios principales de calibre conservado. Se observan secreciones intraluminales que se modifican con la tos. Quistes de aspecto enfisematosos aislados en ambos campos pulmonares, el mayor de 13 mm. Dilatación bronquial clíndrica. Densidades retículares con tenue vidrio esmerilado, asociado a imagen sugerente de árbol en brote en el segmento medial del LM. Grandes vasos mediastínicos de calibre conservado. La arteria pulmonar mide 26 mm, la aorta ascendente 33 mm y la descendente 26 mm. Calcificaciones parietales aórticas. No se observan linfonodos mediastínicos, hiliares ni parietales aumentados de tamaño. Corazón de tamaño normal. Pericardio sin alteraciones. Estructura ósea sin alteraciones significativas.
Impresión: Bronquiectasias y leve cambios inflamatorios peribronquiales en el lóbulo medio. Quistes enfisematosos aislados.